TC de tórax

Descripción de hallazgos:
Sepsis de foco no precisado, derrame pleural drenado, hernia abdominal, sospecha de complicación. Se cuenta con tomografía del 24 de junio de 2019 para comparar. Hallazgos. Vía aérea principal permeable. No se observa focos de condensación. Atelectasia completa del lóbulo inferior derecho y de parte de los lóbulos medio y superior derecho, también se observa atelectasias en banda en el lóbulo inferior izquierdo. Algunas opacidades periféricas en vidrio esmerilado en el segmento anterior del lóbulo superior izquierdo, de menor cuantía que en examen previo. Neumotórax laminar derecho. Moderado a extenso derrame pleural derecho, sin signos de loculación, mayor que en estudio previo. Grandes vasos mediastínicos permeables y de calibre conservado. Corazón de tamaño normal, no se observa derrame pericárdico. Varices adyacentes al esófago distal. No se identifica adenopatías. Catéter central izquierdo con extremo distal en vena cava superior. Drenaje multipropósito a derecha con extremo distal del receso costofrénico lateral. Sin lesiones óseas de carácter destructivo.

Impresión:
Moderado derrame pleural derecho, mayor que en examen previo. Neumotórax laminar derecho, posiblemente secundario a drenaje. Focos de vidrio esmerilado en el lóbulo superior izquierdo, que pueden ser de origen inflamatorio.